Hallazgos: Árbol traqueo-bronquial principal permeable. Hipoinsuflación pulmonar. Leve derrame pleural bilateral. Atelectasias de los segmentos superior, basal posterior y basal lateral del lóbulo inferior derecho, de los segmentos superior, basal posterior y basal lateral del lóbulo inferior izquierdo y parcial de la língula. Nódulo de 4 mm en el segmento lateral del lóbulo medio (imagen 143). Corazón aumentado de tamaño. No se observa derrame pericárdico. Aumento de calibre del tronco de la arteria pulmonar, hasta 31 mm. Aorta de calibre normal. Linfonodos mediastínicos paratraqueales superiores e inferiores derechos aumentados de tamaño, hasta 13 mm de diámetro menor. Catéter venoso central subclavio derecho con extremo distal en aurícula derecha. Esqueleto torácico sin lesiones traumáticas ni infiltrativas evidentes. Leve aumento de densidad de las partes blandas y enfisema en la región supraclavicular izquierda.
Impresión: Leve derrame pleural bilateral. Atelectasias bilaterales. Cardiomegalia. Linfonodos mediastínicos aumentados de tamaño. Aumento de calibre del tronco de la arteria pulmonar.